Tomografía computada de tórax
Hallazgos: Vía aérea principal permeable, con secreciones en la tráquea y bronquios fuentes. Atelectasia completa del lóbulo inferior derecho. Opacidades parcheadas en vidrio esmerilado y de relleno alveolar en los lóbulos superiores. Nódulo sólido de 8 mm en el segmento anterior del lóbulo superior izquierdo. Leve enfisema paraseptal. Leve derrame pleural derecho y laminar izquierdo. Lesión nodular pleural ovalada de baja densidad en el segmento anterior del lóbulo superior izquierdo. Imagen nodular hipovascular en la superficie diafragmática posterior derecha baja de 34 mm. Grandes vasos mediastínicos permeables y dilatación del tronco arteria pulmonar, mide 39 mm. Corazón de tamaño normal, extensas calcificaciones en arterias coronarias. No se observa derrame pericárdico. No se identifica adenopatías mediastínicas. Grandes adenopatías axilares derechas de hasta 28 mm. Nódulos tiroideos bilaterales. Engrosamiento pleural y compromiso del tejido adiposo extrapleural en la región anterior del lóbulo superior izquierdo, que se extiende a la pared torácica, determinando osteólisis del arco costal adyacente, contacta el plano muscular intercostal. Fracturas costales bilaterales en distinta etapa de evolución, una de ellas en relación a una lesión osteolítica en el 10ª arco costal posterior izquierdo. Extremo distal de catéter en vena cava inferior.
Impresión: Adenopatías axilares derechas, engrosamiento pleural nodular anterior izquierdo con extensión a la pared torácica y lesiones costales bilaterales de aspecto neoplásico secundario. Derrame pleural bilateral mayor a derecha. Dilatación de la arteria pulmonar. Ateromatosis aortocoronaria. Nódulo pulmonar de lóbulo superior izquierdo de naturaleza indeterminada. Vidrio esmerilado y relleno alveolar en lóbulos superiores, que puede ser de origen inflamatorio. Leve enfisema pulmonar.